Hallazgos: Corazón y vasos del mediastino de calibre normal, discreto crecimiento de la aurícula izquierda. No observo adenopatías mediastínicas o hiliares. No hay derrame pleural ni pericárdico, tampoco calcificaciones a este nivel. Adecuada insuflación pulmonar. Mínimo enfisema en los lóbulos superiores. No observo focos de consolidación ni compromiso intersticial pulmonar.
Impresión: Leve cardiomegalia. Mínimo enfisema pulmonar.